TC de tórax

Hallazgos:
Importante incremento de tamaño del nódulos y masas pulmonares bilaterales, la mayor ubicada en lóbulo superior izquierdo, con importante efecto de masa desplazando corazón y estructuras mediastínicas hacia la derecha. Mide 13 cm de la actualidad siendo previamente de 8 cm. La lesión comprime la arteria pulmonar principal, así como venas y arterias pulmonares ipsilaterales. Determina disminución de amplitud bronquial adyacentes. Significativo incremento de tamaño de masas en el lóbulo inferior derecho. Persiste foco condensante en segmento apicoposterior del lóbulo superior izquierdo con broncograma aéreo de 30 mm, que no ha variado de tamaño respecto del control previo. Han agregado pequeños focos condensantes peribroncovasculares en ambos lóbulos inferiores y lóbulo medio, no visible en estudio previo. Menor cuantía del derrame pleural bilateral, con calcificaciones a izquierda probablemente secundaria pleurodesis. Aorta de calibre normal, con placas ateromatosas parcialmente calcificadas. Tronco vasculares supraaórticos de calibre normales. Persisten adenopatías subcarinales y en ambos hilios pulmonares, mayor izquierda, que mide 15 mm de diámetro menor en la actualidad siendo previamente de 10 mm. Determinan estenosis bronquial para segmentos lingular y segmento basal anterior del lóbulo inferior derecho. Se ha agregado pequeña adenopatía supraclavicular izquierda de 10 mm. Leve derrame pericárdico no visible en estudio previo. Corazón sin variación de tamaño. Catéter de quimioterapia yugular derecho con extremo distal en vena cava superior. Lesión ósea destructiva humeral izquierda con irregularidad cortical, que evidencia progresión respecto del control previo. No se han agregado nuevas lesiones óseas. Nódulo hipodenso hepático sin cambios.

Impresión:
Importante progresión de nódulos y masas pulmonares bilaterales respecto del control previo. La masa del lóbulo superior izquierdo determina desplazamiento mediastínico, compresión de estructuras vasculares y de la vías aérea adyacente. Pequeños focos condensantes peribroncovasculares bilaterales que pueden corresponder a fenómenos inflamatorios en evolución o congestión linfática. Menor cuantía del derrame pleural bilateral respecto del control previo. Progresión de lesión ósea humeral izquierda. Incremento de tamaño de adenopatías hiliares, mediastínicas y cervicales bajas. Leve derrame pericárdico.